TC de tórax
Hallazgos: Tráquea y bronquios principales permeables, la tráquea presenta importante desviación hacia la derecha por retracción del LSD, secreciones en la porción dependiente. Atelectasia cicatricial total del LSD y LM, y parcial del LSI y língula. No se demostró lesiones pulmonares cavitadas. Extensas bronquiectasias de distribución difusa asociadas a imágenes de impactación mucosa bronquial y pequeños focos periféricos de consolidación especialmente hacia ambos lóbulos superiores. Aorta torácica de calibre normal, con calcificación del arco. Corazón de tamaño conservado. No observo adenopatías mediastínicas. Hernia hiata por deslizamiento, de aproximadamente 5 cm. Mínimo derrame pleural bilateral. Ganglios calcificados en la región subcarinal y paratraqueal .
Impresión: Extensas secuelas parequimatosas pulmonares con atelectasias cicatriciales bilaterales de predominio en lóbulos superiores. Bronquiectasias difusas, asociada a impactación mucosa en vía aérea pequeña y pequeños focos de consolidación. Leve derrame pleural bilateral. Hernia hiatal por deslizamiento. Ateromatosis aórtica.